Informe de TC de tórax

Descripción de hallazgos:
Árbol traqueo-bronquial principal permeable. No se observa focos de condensación ni nódulos sospechosos. Superficies pleurales y pericardio sin alteraciones. Corazón de tamaño normal. Grandes vasos mediastínicos de trayecto y calibre conservados. No se observa linfonodos mediastínicos mayores a 10 mm de diámetro. Esqueleto torácico sin lesiones traumáticas ni infiltrativas evidentes.

Impresión:
Estudio sin hallazgos patológicos.